Tomografía computada de tórax
Hallazgos: Artefacto de movimiento cardíaco y respiratorio, que degrada la calidad del estudio. Adecuado contraste de arteria pulmonar y ramas principales. No se observa defectos de llene sugerentes de trombos. Tronco de la arteria pulmonar de calibre normal. Cámaras cardiacas de tamaño conservado, con una relación de VD - VI menor de 1. Aorta torácica de calibre normal. Linfonodos mediastínicos de tamaño normal. Vía aérea principal permeable. No se observa focos de condensación ni nódulos pulmonares sospechosos. Atelectasia subsegmentaria basal derecha. No se observa derrame pleural. Esqueleto torácico sin lesiones destructivas.
Impresión diagnóstica: Examen sin evidencias de tromboembolismo pulmonar.